Hallazgos: Neumonía lobar superior derecha, sospecha de complicación, mielodisplasia en estudio. Hallazgos. Vía aérea principal permeable. Extenso foco de condensación que compromete los segmentos apical y posterior del lóbulo superior derecho, sin cavitaciones. Otros pequeños focos de relleno alveolar peribroncovasculares en todos los lóbulos, mayores en el lóbulo inferior izquierdo, acompañados de opacidades en vidrio esmerilado y densidades nodulares centrolobulillares. Derrame pleural derecho leve. Grandes vasos mediastínicos permeables, aumento de calibre de la arteria pulmonar, mide 34 mm. Corazón de tamaño normal, calcificaciones en arterias coronarias. Pequeño nódulo tiroideo derecho hipodenso de 5 mm. Adenopatías mediastínicas prevasculares, paratraqueales superiores e inferiores y subcarinales de hasta 13 mm. Sin lesiones óseas de carácter agresivo. Pequeñas calcificaciones en el tejido adiposo subcutáneo de la pared torácica derecha. Pequeñas imágenes focales hepáticas menores de 5 mm, no caracterizables por este método.
Impresión: Hallazgos compatibles con neumonía multifocal, con foco de mayor tamaño en el lóbulo superior derecho. Leve derrame pleural derecho. Adenopatías mediastínicas. Dilatación de la arteria pulmonar. Ateromatosis coronaria. Pequeño nódulo tiroideo derecho.